Tomografía computada de tórax
Descripción de hallazgos: Arbol tráqueo bronquial principal permeable. Los nódulos pulmonares han disminuido de tamaño, a modo de ejemplo nódulo del segmento lateral del lóbulo medio que en el examen previo medía 9.6 mm. actualmente mide 6.7 mm. Nódulo de segmento basal lateral del lóbulo inferior derecho que en examen previo medía 13 mm. en el examen actual mide 9 mm. Nódulo del segmento superior del lóbulo inferior derecho que en el examen previo medía 6 mm. actualmente mide 5.7 mm. y nódulo basal posterior de lóbulo inferior izquierdo que en examen media 9 mm. actualmente mide 7.6 mm. Las adenopatías mediastínicas igualmente han disminuido de tamaño, a modo de ejemplo una adenopatía paratraqueal anterior derecha que medía 17 mm. en el examen actual mide 11 mm., y una adenopatía aorto-pulmonar que medía 2.5 cm. actualmente mide 1.6 cm. Persisten las múltiples lesiones óseas líticas costales, clavícula derecha, con menor componente de partes blandas. No se advierte nuevas lesiones. Persiste enfisema pulmonar de carácter leve y predominio en lóbulos superiores.
Impresión: Control de neoplasia renal, con disminución de tamaño de las lesiones secundarias pulmonares y adenopatías mediastínicas.